Descripción de hallazgos:
Se logra adecuado contraste a nivel de arteria pulmonar y sus ramas segmentarias. No se identifican defectos de llene endoluminales compatibles con trombos. Arteria pulmonar de calibre normal, mide hasta 26 mm de diámetro máximo. La relación ventrículo derecho - ventrículo izquierdo es menor a 1 y no se observa desviación del tabique interventricular hacia la izquierda. Aorta toráxica, troncos arteriales supra aorticos y arteria pulmonar de calibre normales y permeables. Corazón aumentado de tamaño sin derrame pericardico. Árbol tráqueo-bronquial principal de calibre normal. Nódulo en segmento apico posterior, que mide 11 mm, ya presente en examen previo. No hay derrame pleural ni neumotórax. Pequeñas imágenes quísticas en parénquima pulmonar, de hasta 7 mm. No se observa linfonodos mediastínicos mayores a 10 mm.

Impresión:
Examen negativo para tromboembolismo pulmonar actual. Nódulo pulmonar presente en examen previo. Cardiomegalia